Descripción de hallazgos:
El nódulo sólido espiculado de 5 mm de lóbulo superior izquierdo ha aumentado de tamaño a 14 mm. Presenta una pequeña indentación de la superficie pleural adyacente. El nódulo sub sólido adyacente mide actualmente 17 mm (medía 12 mm). En el hilio izquierdo ha aparecido un linfonodo de 8 mm. Los linfonodos mediastínicos paratraqueales y aorto pulmonares no presentan cambios de tamaño y no exceden los 10 mm en el eje menor No se identifican otros nódulos pulmonares sospechosos. Imagen aislada de enfisema centrolobulillar en el lóbulo superior derecho. No se observa derrame pleural. No se observan nódulos en glándulas suprarrenales.

Impresión:
Aumento de tamaño del nódulo sólido y sub sólido del lóbulo superior izquierdo, ambos sospechosos de lesión neoplásica. Trazas de enfisema centrolobulillar.